Tomografía computada de tórax
Hallazgos: Tráquea y bronquios de calibre normal, permeables. Persiste opacidad nodular focal paravertebral peribronquiolar en segmento basal posterior del lóbulo inferior derecho, que mide 7 mm y no ha variado de tamaño respecto del control tomográfico previo. No se han agregado nuevas lesiones nodulares pulmonares ni áreas de condensación. Persiste engrosamiento intersticial subpleural en lóbulo superior izquierdo anterior determinado por fenómenos post actínicos. Superficies pleurales lisas, sin derrame. Corazón de tamaño normal. Arteria pulmonar de calibre normal. Aorta de calibre y trayecto normales, con placas de ateroma calcificadas en las paredes. Catéter venoso subclavio izquierdo con extremo distal en vena braquiocefálica izquierda. No se han agregado adenopatías mediastínicas ni axilares. Pequeña hernia de hiato por deslizamiento, sin cambios. No se han agregado lesiones óseas destructivas.
Impresión: Opacidad nodular en lóbulo inferior derecho que no ha variado significativamente . Resto del examen sin cambios.